Hallazgos: Árbol traqueo-bronquial principal permeable. Pulmones adecuadamente insuflados. Se identifica nódulos de 2 mm en el segmento apical del LSD (imagen 52), de 4 mm en el segmento anterior de LSD (imagen 70) y de 5 mm en segmento lateral del LM (imagen 78). tenues opacidades reticulares pulmonares periféricas, algo mayores en los lóbulos inferiores. No se observa panal. Imágenes de enfisema centrolobulillar aislado izquierdo. No se observan imágenes de condensación Superficies pleurales y pericardio sin alteraciones. Corazón de tamaño normal. Grandes vasos mediastínicos de trayecto y calibre normales. No se observa linfonodos mediastínicos aumentados de tamaño. Esqueleto torácico sin lesiones traumáticas ni infiltrativas evidentes
Impresión: Pequeños nódulos pulmonares derechos de naturaleza indeterminada Escasos cambios fibróticos pulmonares bibasales.